Tomografía computada de tórax

Hallazgos:
Examen con buena opacificación de la arteria pulmonar. No se observa defectos de llene en el árbol arterial pulmonar sugerentes de trombos. Tronco de arteria pulmonar de 29 mm. Leve dilatación de la aorta ascendente, mide 41. Calcificaciones del arco aórtico y aorta descendente. Cámaras cardíacas de tamaño conservado con relación VD/VI < 1. Calcificación de las arterias coronarias. Persiste el patrón reticular de predominio basal y periférico con algunas bronquielectasias acción, sin panal. Se han resuelto los focos de vidrio esmerilado. Persisten nódulos pulmonares bilaterales, sin cambios significativos. No se han agregado nuevos nódulos. No se identifica focos de condensación. Árbol traqueo-bronquial principal permeable con algunas secreciones en tráquea. Placa pleural parcialmente calcificada en la superficie diafragmática izquierda. No se observa derrame. Algunos linfonodos mediastínicos e hiliares calcificados. No se identifica adenopatías. Prótesis humeral derecha. Pequeña hernia hiatal por deslizamiento. Bocio leve.

Impresión diagnóstica:
Examen sin evidencias de tromboembolismo pulmonar. Enfermedad pulmonar intersticial difusa con elementos de fibrosis, con patrón de probable UIP. Leve dilatación de la aorta ascendente. Ateromatosis cálcica aortocoronaria. Placa pleural parcialmente calcificado basal izquierda, inespecífica.